Tomografía computada de tórax

Descripción de hallazgos:
Nódulos pulmonares sin cambios de tamaño al comparar con estudio anterior. No han aparecido otros nódulos. No se observan focos de consolidación. Superficies pleurales normales. Arteria subclavia derecha aberrante, como variante. La aorta ascendente mide 28 mm, la descendente 20 y la arteria pulmonar principal 25. Corazón de tamaño normal. Linfonodos mediastínicos de tamaño normal.

Impresión diagnóstica:
Metástasis pulmonares sin cambios de tamaño al comparar con estudio previo.